TC de tórax

Hallazgos:
Árbol traqueo-bronquial principal permeable. No se observan imágenes de condensación. Algunas opacidades subpleurales posteriores bilaterales, de aspecto atelectásico. Nódulo calcificado de 4 mm en segmento apical del lóbulo superior derecho, benigno. No se observan otros nódulos mayores de 2 mm. Trazas de enfisema pulmonar. Pericardio sin alteraciones. No se observa derrame pleural. Grandes vasos mediastínicos de calibre y trayecto normales. Algunas placas ateromatosas mixtas aórticas. No se observan linfonodos mediastínicos ni hiliares aumentados tamaño. Algunos linfonodos paratraqueales inferiores e hiliares derechos y prevasculares calcificados. Lesión esclerótica parcialmente definida en el aspecto posterior lateral izquierdo del cuerpo vertebral de T10, no asociada a lesión de partes blandas. Hemangioma del cuerpo vertebral de T9. MPRESIÓN: Lesión esclerótica cuerpo vertebral de T10, de naturaleza indeterminada. Eventualmente puede ser mejor caracterizada con RM. Ateromatosis aórtica leve.